Tomografía computada de tórax

Hallazgos:
Árbol traqueo-bronquial principal permeable. Engrosamiento bronquial en el LID y secreciones asociado a atelectasia subsegmentaria basal derecha y tenues opacidades en vidrio esmerilado, lo que puede ser secundario a la evolución de un proceso inflamatorio-infeccioso previo. No se observan linfonodos mediastínicos aumentados de tamaño. Corazón de tamaño normal. Pericardio sin alteraciones. Grandes vasos mediastínicos de trayecto y calibre normales. Ateromatosis calcificada de aorta y sus ramas supra aórticas. No se observa derrame pleural. Esqueleto torácico sin lesiones destructivas. Dilatación de la vía biliar extrahepática que se afina hacia distal.

Impresión diagnóstica:
Signos inflamatorios bronquiales en el LID, con vidrio esmerilado periférico y atelectasias subsegmentarias que pueden ser secundarios a un proceso inflamatorio-infeccioso previo.